Informe de TC de tórax

Hallazgos:
Árbol traqueo bronquial principal permeable. Pulmones adecuadamente insuflados, sin imágenes de condensación ni nódulos sospechosos. Nódulo sólido poligonal de 6 mm en lóbulo medio con aspecto de linfonodo intra pulmonar y otro de 4mm con calcificación parcial en la língula, benignos. Superficies pleurales y pericardio sin alteraciones. Corazón de tamaño normal. Grandes vasos mediastínicos de trayecto y calibre normales. No se observan linfonodos mediastínicos ni hiliares aumentados de tamaño. Esqueleto torácico sin lesiones agresivas.

Impresión:
Estudio sin hallazgos patológicos.